TC de tórax

Descripción de hallazgos:
Árbol tráqueo-bronquial principal permeable. Escasas secreciones traqueobronquiales. Atelectasia lineal en segmento anterior del lóbulo superior derecho, lóbulo medio y una en banda segmentaria basal posterior del lóbulo inferior izquierdo, está última asociada a bronquiectasias cilíndricas. Nódulo calcificado de 2 mm en segmento basal anterior del lóbulo inferior derecho (222), benigno. Pequeños focos de opacidad en vidrio esmerilado y opacidades nodulares centrolobulillares en segmentos basales posterior y lateral del lóbulo inferior izquierdo. Pericardio sin alteraciones. Corazón de tamaño normal. Calcificaciones en vasos coronarios. Grandes vasos mediastínicos de calibre y trayecto conservados. Adenopatía hiliar izquierda de 10 mm. Algunos linfonodos periesofágicos de hasta 6 mm. Secuelas de fractura del cuarto y quinto arco costal derechos, con falta de consolidación del cuarto arco. Espondilosis dorsal. No se observan lesiones óseas infiltrativas evidentes en el esqueleto torácico.

Impresión diagnóstica:
Atelectasia basal posterior del lóbulo inferior izquierdo asociado a pequeñas bronquiectasias. Pequeños focos y nódulos en vidrio esmerilado en lóbulo inferior izquierdo, de aspecto inflamatorio infeccioso. Adenopatía hiliar izquierda, posiblemente reactiva. Ateromatosis de vasos coronarios.